Hallazgos:
Examen técnicamente adecuado, con buena opacificación de la arteria pulmonar y sus ramas. No se observan defectos de llene en el árbol arterial pulmonar compatibles con trombos. Tronco de la arteria pulmonar de 28 mm de diámetro. Corazón de tamaño normal. La relación VD - VI es menor de 1. Grandes vasos mediastínicos de trayecto y calibre conservados. Ateromatosis calcificada aórtica. No se observan linfonodos mediastínicos aumentados de tamaño. Superficies pleurales y pericardio sin alteraciones. Tráquea y bronquios principales permeables. Atelectasias lineales en lóbulo medio y en lóbulos inferiores. No se identifica imagen de condensación ni nódulos. Esqueleto torácico sin lesiones traumáticas ni destructivas. Cambios degenerativos en columna lumbar.

Impresión diagnóstica:
Examen sin evidencia de tromboembolismo pulmonar. Ateromatosis aórtica.